HALLAZGOS:
Árbol traqueo bronquial principal permeable. Pulmones adecuadamente insuflados. No se observa focos de condensación. No se observa nódulos pulmonares sospechosos. Superficies pleurales y pericárdicas sin alteraciones. Corazón de tamaño normal. Grandes vasos mediastínicos de trayecto y calibre conservado. No se observa linfonodos mediastínicos mayores de 10 mm de diámetro menor. Esqueleto torácico sin lesiones traumáticas ni destructivas evidentes.

IMPRESIÓN:
Examen sin evidencias de diseminación de su enfermedad .